HALLAZGOS:
Árbol traqueo bronquial principal permeable. Pulmones bien insuflados, sin imágenes sugerentes de condensación. No se observan nódulos sospechosos. Leve enfisema centrolobulillar y paraseptal en ambos ápices, mayor a derecha. Superficies pleurales y pericardio sin alteraciones. Escasas placas ateromatosas parcialmente calcificadas, estables, que no determinan estenosis significativa en el origen de la subclavia izquierda, y el tronco braquio cefálico derecho. Placas de ateroma cálcicas en arterias coronarias. No se observan linfonodos mediastínicos aumentados de tamaño. Esqueleto torácico sin lesiones traumáticas ni destructivas. Fracturas costales izquierdas no desplazadas con signos de consolidación en evolución

IMPRESIÓN:
Examen sin hallazgos sugerentes de diseminación secundaria. Leve enfisema en ambos ápices, mayor a derecha. Ateromatosis aórtica, de los vasos supraaórticos y arterias coronarias.